Hallazgos: Vía aérea central principal permeable. Han parecido numerosos focos de condensación bilaterales de morfología nodular, la mayoría de ellos marginados y en relación a áreas de vidrio esmerilado. Existe un foco de condensación de mayor tamaño a nivel de la bifurcación de las estructuras broncovasculares de la língula y la mayoría de los restantes focos nodulares nodulares se localizan en ambos lóbulos superiores, lóbulo medio y lóbulo inferior derecho. Los nódulos con patrón de calcificación benigno, sin cambios. Engrosamiento liso de los septos, más evidente hacia la periferia de las regiones posteriores y algunas tenues opacidades en vidrio esmerilado bilaterales peribroncovasculares de predominio central y otras subpleurales. Corazón de tamaño normal. Similar leve derrame pericárdico. Se agregado derrame pleural bilateral leve con densidad líquida y sin signos de loculación. Tronco de la arteria pulmonar de calibre normal, mide 27 mm. Aorta torácica y vasos de arcos permeables, de calibre normal, con finas placas cálcicas en arco y aorta descendente y en arterias subclavias. Vía venosa subclavia derecha con extremo distal del catéter en vena cava superior. Si bien han aumentado de tamaño algunos linfonodos mediastínicos, son menores de 10 mm. Persisten leves cambios de aspecto edematoso del celular subcutáneo de la pared torácica anterior. Lesiones escleróticas en cuerpos vertebrales dorsales sin cambios. Bocio multinodular con extensión intratorácica, sin variación.
Impresión diagnóstica: Ha aparecido una condensación izquierda y numerosos otros focos nodulares bilaterales que impresionan de probable origen infeccioso inflamatorio. Considerar dentro de las posibilidades aspergilosis angio invasiva dado los antecedentes. Se ha agregado leve derrame pleural bilateral. Leve derrame pericárdico. Resto sin nuevos hallazgos.